Descripción de hallazgos: Se obtiene adecuada opacificación del tronco de la arteria pulmonar, sus ramas principales, lobares, segmentarias y subsegmentarias, sin imágenes de trombos. El tronco de la arteria pulmonar mide 22 mm de diámetro. Corazón de tamaño normal, con relación VD/VI menor a 1. Derrame pericárdico leve. Adenopatías mediastínicas paratraqueales superiores derechas e inferiores bilaterales, paraaorticas, aortopulmonares, subcarinales e hiliares izquierdas, las que comprimen parcialmente la rama izquierda de la arteria pulmonar. Adenopatias supraclaviculares izquierdas. Arbol traqueobronquial principal permeable, Nódulo espiculado de 2 cm de diámetro, en el segmento lingular superior. Amputa el bronquio respectivo. Presenta bandas atelectasicas hacia la periferia. No se observa otros nódulos en el parénquima pulmonar. Enfisema centroacinar y paraseptal bilateral. Atelectasias parciales en el aspecto posterior de ambos lóbulos inferiores. Leve derrame pleural izquierdo. Leve neumotórax derecho . Tubo de drenaje pleural derecho, avanzado solo 15 mm en la cavidad pleural.
Impresión: Examen negativo para TEP. Neoplasia pulmonar en la língula superior asociado a adenopatías hiliares ipsilaterales y mediastínicas. Adenopatias supraclaviculares izquierdas. Enfisema pulmonar. Leve derrame pleural izquierdo. Leve neumotórax derecho. Leve derrame pericárdico.